Informe de TC de tórax
Hallazgos: Árbol traqueo-bronquial principal permeable. Áreas parcheadas difusas de vidrio esmerilado de predominio periférico y basal, algunas de ellas condensantes, mayor hacia las bases. Focos de condensación periférica subpleurales en los segmentos basales de ambos lóbulos inferiores. No se identifican nódulos sospechosos. Superficies pleurales y pericardio sin alteraciones. Corazón de tamaño normal. Grandes vasos mediastínicos de trayecto y calibre normales. Adenopatías paratraqueales izquierdas y paraaórticas de hasta 12 mm. Esqueleto torácico sin lesiones de aspecto agresivo.
Impresión diagnóstica: Focos de aumento de la densidad con distribución que asemeja una neumonía organizada, hallazgo considerado típico para neumonía COVID19. Adenopatías mediastínicas inespecíficas.